Tomografía computada de tórax
Hallazgos: Árbol tráqueo-bronquial principal permeable. No se observa focos de condensación. Nódulo de 2 mm calcificado, en el segmento ápico-posterior del lóbulo superior izquierdo, sin relevancia patológica. No se observa nódulos mayores a 4 mm. No se identifica derrame pleural. Corazón de tamaño normal. Pericardio sin alteraciones. Grandes vasos mediastínicos de trayecto y calibre conservados. No se observa linfonodos mediastínicos mayores a 10 mm. No se observa lesiones óseas traumáticas ni destructivas del esqueleto óseo torácico. Pequeños focos osteoblásticos menores de 4 mm en arcos costales, inespecíficos, pueden corresponder a focos de enostosis. Osificación del ligamento longitudinal anterior compatible con DISH.
Impresión diagnóstica: Examen sin evidencias de diseminación intratorácica de primario conocido.